Antecedentes:
Cáncer pulmonar operado en 2016. Se compara con examen de noviembre de 2018.

Hallazgos:
Vía aérea principal permeable. Signos de lobectomía media. No se observa focos de condensación ni nódulos pulmonares de morfología sospechosa. Superficie pleural lisa, sin derrame. Persiste lesión ovalada con densidad central de líquido en relación al plano de sutura, mide aproximadamente 28 x 10 mm (examen previo 27 x 9 mm). Grandes vasos mediastínicos permeables y de calibre normal. Placas de ateroma hipodensas en la aorta descendente. Leve dilatación de arteria bronquial derecha desde la aorta ascendente proximal, mide 2,7 mm. Corazón de tamaño normal, no se observa derrame pericárdico. Gruesa calcificación mamaria izquierda. No se observa lesiones óseas de aspecto agresivo.

Impresión:
Sin evidencias de diseminación o recidiva local.